Hallazgos: El nódulo del segmento anterior de lóbulo superior derecho (imagen 114) ha aumentado de tamaño, mide 7 mm de diámetro (4 mm en marzo de 2017, 2 mm en noviembre de 2016). El nódulo de 3 mm del lóbulo inferior derecho no ha variado de tamaño (imagen 168). Tráquea y bronquios principales permeables. Estructuras vasculares mediastínicas de trayecto y calibre normales. Catéter de quimioterapia con su extremo distal en vena cava superior. No se observa linfonodos mediastínicos aumentados de tamaño. Corazón de tamaño normal. Pericardio fino.
Impresión: Nódulo del lóbulo superior derecho en crecimiento, compatible con metástasis.